TC de tórax

Descripción de hallazgos:
Vía aérea principal permeable. No se observa imágenes de condensación. No se observa derrame pleural ni neumotórax. Grandes vasos mediastínicos de trayecto y calibre conservados. Corazón de tamaño normal. Linfonodos mediastínicos e hiliares de tamaño normal.

Impresión:
Examen sin hallazgos patológicos.